TC DE TÓRAX

DESCRIPCIÓN DE HALLAZGOS:
Enfisema centrolobulillar. Persisten los nódulos pulmonares visualizados en estudio previo, sin cambios de morfología ni tamaño. No se observan nuevos nódulos. Ateromatosis aórtica y de arterias coronarias. Corazón aumentado de tamaño. Electrodo marcapaso con extremo en ventrículo derecho. Leve derrame pericárdico.

IMPRESIÓN:
Nódulos pulmonares de aspecto tomográfico indeterminado, sin cambios al comparar con estudio previo. Enfisema pulmonar. Cardiomegalia. Leve derrame pericárdico.